Tomografía computada de tórax
Descripción de hallazgos: Se han repermeabilizado los defectos de llene intraluminales descritos en el examen previo, persistiendo algunos septos lineales y mínimo defectos marginales hacia las ramas segmentarias del segmento posterior del lóbulo superior derecho, de aspecto residual. Tronco de la arteria pulmonar mide 27 mm, de diámetro. Corazón de tamaño normal, con relación VD / VI menor a 1. Grandes vasos mediastínicos son de trayecto y calibre normales. No se observa linfonodos mediastínicos aumentados de tamaño. No se observa derrame pleural ni pericárdico. Arbol traqueo bronquial principal permeable. Banda atelectásica subsegmentaria del lóbulo medio, que se acompaña de una cavitacion de 10 mm. en el aspecto basal medial del mismo lobulo, y bronquiectasias quisticas agrupadas, ya no presentan contenido liquido respecto al examen previo, que impresiona de aspecto residual. Esqueleto torácico sin lesiones destructivas.
Impresión: Signos de tromboembolismo pulmonar segmentario a derecha en resolución. Banda atelectásica con bronquiectasias agrupadas y pequeña cavitación basal medial en LM, de aspecto cicatrizal.